TC de tórax

Hallazgos:
Árbol traqueo-bronquial principal permeable. Pulmones hipoinsuflados, sin nódulos sospechosos. Extensos opacidades condensantes y en vidrio esmerilado asociado a engrosamiento septal con patrón en empedrado, de distribución periférica y peribroncovascular, de predominio posterior y basal, algo mayores a derecha. Superficies pleurales y pericardio sin alteraciones. Corazón de tamaño normal. Calcificaciones en arterias coronarias. Grandes vasos mediastínicos de trayecto y calibre normales. Algunas calcificaciones parietales en aorta descendente. No se observa linfonodos aumentados de tamaño. Esqueleto torácico sin lesiones infiltrativas ni traumáticas. Pequeño nódulo calcificado en el lóbulo tiroideo izquierdo. Microlitiasis renal bilateral.

Impresión:
Hallazgos tomográficos altamente sugerentes de neumonía por COVID-19. Ateromatosis aortocoronaria. Nódulo tiroideo izquierdo.